Tomografía computada de tórax

Antecedentes clínicos:
Síndrome consuntivo. Tabaquismo crónico. Trastorno conductual.

Hallazgos:
Tráquea y bronquios permeables. Bronquiectasias cilíndricas en el lóbulo medio y língula, asociado impactación mucosa de la vía aérea. Enfisema pulmonar centrolobulillar y paraseptal moderado a severo, mayor en la regiones medias y superiores. En el segmento posterior del lóbulo superior derecho se observa una lesión aplanada, pseudonodular, con calcificaciones en su espesor que mide 3,5 x 2 cm, con una banda que la une a la superficie pleural, de aspecto cicatricial. Una lesión similar es visible en el lóbulo superior izquierdo en el segmento apicoposterior. No se observan nódulos sospechosos. No se observa derrame pleural. Aorta torácica y arteria pulmonar de calibre conservado. Corazón prominente en el VI. Placas de ateroma en la pared aórtica en arterias coronarias. No se observan adenopatías hiliares o mediastínicas. Linfonodos subcarinales prominente, mide 12 mm. Estructura ósea sin lesiones.

Impresión:
Enfisema pulmonar moderado a severo. Lesiones cicatriciales en ambos lóbulos superiores. Bronquiectasias en el lóbulo medio y língula. Aterosclerosis aórtica y coronaria.